Informe de TC de tórax

Hallazgos:
Tráquea y bronquios principales permeables, de calibre normal. Parénquima pulmonar de estructura normal, sin focos de condensación. Nódulos calcificados sin cambios. Los nódulos del lóbulo superior derecho descritos en examen anterior han regresado parcialmente y actualmente se observan algunas opacidades lineales en esta zona. No hay focos de condensación. No se observa derrame pleural. Grandes vasos de trayecto y diámetro normales. La aorta ascendente mide 30 mm, y la descendente 24 mm. El tronco de la arteria pulmonar mide 23 mm. Corazón de tamaño normal. Pericardio sin alteraciones. Linfonodo retrocrural levemente aumentado de tamaño, sin variaciones. Cambios quirúrgicos de gastrectomía total.

Impresión:
Regresión parcial de los nódulos visualizados en el lóbulo superior derecho.